Descripción de hallazgos:
Árbol tráqueo-bronquial principal permeable. Grandes vasos mediastínicos de trayecto y calibre normal. Pulmones bien insuflados, sin imágenes de condensación. Nódulos de 3 mm en los segmento superior y basal anterior del lóbulo inferior derecho. Nódulo de 2 mm en el segmento basal lateral del lóbulo inferior izquierdo. Nódulos subpleurales bilaterales de hasta 4 mm. Nódulo calcificado de 2 mm en segmento basal lateral del lóbulo inferior izquierdo, benigno. Imagen aislada de enfisema en el lóbulo superior izquierdo. No se observa derrame pleural. No se observa linfonodos mediastínicos aumentados de tamaño. Corazón de tamaño normal. Reservorio de quimioterapia con catéter subclavio izquierdo, con extremo distal en vena cava superior.

Impresión diagnóstica:
Nódulos pulmonares bilaterales de naturaleza indeterminada, estables en tamaño.